Hallazgos:
Tráquea y bronquios principales permeables. No se observan focos de condensación. Nódulo sólido, en el segmento superior del lóbulo inferior derecho (imagen 165), que ha aumentado de tamaño, actualmente mide 10 mm, antes de 8 mm (420 mm3 vs 349 mm3). Estabilidad de los pequeños nódulos sólidos de 4 mm en el segmento lateral LM. Superficies pleurales sin alteraciones. Corazón de tamaño normal, no se identifica derrame pericárdico. Grandes vasos mediastínicos de trayecto y calibre conservado. En particular, la arteria pulmonar mide 20 mm de diámetro. Placas de ateroma calcificadas en el anillo aortico, arco aórtico y en la aorta descendente. No se observan linfonodos mediastínicos ni axilares aumentados de tamaño. Esqueleto torácico sin lesiones de aspecto agresivo. Leve espondilosis dorsal.

Impresión diagnóstica:
Aumento de tamaño del nódulo ubicado en el segmento superior del lóbulo inferior derecho. Estabilidad del resto de los nódulos pulmonares que se controlan. Ateromatosis aórtica.